HALLAZGOS:
Árbol tráqueo-bronquial principal permeable. Grandes vasos mediastínicos de trayecto y calibre normal. Pulmones bien insuflados, sin sombras de condensación ni nódulos. No se observa derrame pleural. Opacidades lineales de aspecto residual en el lóbulo medio. No se observa linfonodos mediastínicos aumentados de tamaño. Linfonodos hiliares calcificados Corazón de tamaño normal. Enfermedad degenerativa de columna dorsal.

IMPRESIÓN:
Examen sin hallazgos significativos.